HALLAZGOS: Se logra adecuada opacificación de arteria pulmonar y sus ramas segmentarias. No se observan defectos de llene sugerentes de trombos. Arteria pulmonar a nivel de la bifurcación de calibre normal, (mide 26 mm). Cámaras cardiacas de tamaño normal, con relación VD/VI menor a uno, sin desviación septal. Grandes vasos mediastínicos de trayecto y calibre normal. Arbol traqueobronquial principal permeable. Pulmones bien insuflados, sin imágenes de condensación. No se observa derrame pleural. No se identifican linfonodos mediastínicos aumentados de tamaño.
IMPRESIÓN DIAGNÓSTICA: Examen negativo para tromboembolismo pulmonar. No se visualizan otros hallazgos de carácter patológico en este examen.